Hallazgos: Árbol tráqueo-bronquial principal permeable. Grandes vasos mediastínicos de trayecto y calibre normal. Pulmones bien insuflados. Los pequeños focos de condensación lobulillares del lóbulo inferior derecho y lóbulo medio, han disminuido de tamaño y densidad. No se observa derrame pleural. No se observa linfonodos mediastínicos aumentados de tamaño. Corazón de tamaño normal.
Impresión: Disminución de los focos de condensación pulmonar lobulillares.